INFORME DE TC DE TÓRAX

HALLAZGOS:
Traquea y bronquios permeables, de calibre conservado. Enfisema pulmonar centro-lobulillar y paraseptal mayor en los lóbulos superiores. No se observan focos de condensación. Pequeños nódulos pulmonares no mayores de 3 mm, presentes en exámenes anteriores, sin cambios. Superficies pleurales normales. Corazón sin cambios. Grandes vasos de trayecto normal. tronco de la arteria pulmonar levemente aumentada de calibre, mide 31 mm. Linfonodos hiliares y mediastínicos de tamaño normal.

IMPRESIÓN DIAGNÓSTICA:
Enfisema pulmonar. Pequeños nódulos pulmonares sin cambios al comparar con estudios previos.